Tomografía computada de tórax

Descripción de hallazgos:
Árbol traqueo-bronquial principal permeable. Pulmones adecuadamente insuflados, sin imágenes de condensación ni nódulos. Superficies pleurales y pericardio sin alteraciones. Corazón de tamaño normal. Se observan defectos de llene hipodensos de aspecto agudo en ramas de la arteria pulmonar para los segmentos basal del lóbulo inferior y para el segmento medial del lóbulo medio, compatibles con trombos. Tronco de la arteria pulmonar de 24mm de diámetro. Cámaras cardiacas de tamaño conservado, con relación VD/VI < 1. Grandes vasos mediastínicos sin alteraciones. No se observan linfonodos mediastínicos aumentados de tamaño. Esqueleto torácico sin lesiones traumáticas ni infiltrativas evidentes. Hígado de forma, tamaño y densidad normales. de la periferia del segmento VII se observa una lesión focal de contornos mal delimitados, heterogénea, hipervascular, mide 79 mm en su eje mayor. Trombosis parcial del tronco de la vena porta y total de la vena cava inferior Adenopatías ligamento gastrohepático de hasta 40 mm

Impresión:
Tromboembolismo pulmonar agudo con compromiso de arterias segmentarias para el LID y LM sin signos de sobrecarga del ventrículo derecho No hay signos de diseminación secundaria intratoracica Lesión focal hepática derecha aspecto neoplásico asociada adenopatías de ligamento gastrohepatico Nota: Se avisa a Servicio de Cirugía del anexo 88403 sobre el hallazgo radiológico.